TC de tórax
Hallazgos: Adecuado contraste del tronco en arteria pulmonar hasta sus ramas subsegmentarias sin observarse dilataciones ni imágenes endoluminales sugerentes de trombos. Aorta y vasos supra aórticos de calibre conservado y permeables. Cavidades cardíacas sin alteraciones. Índice de VD/VI menor a 1. No se observan linfonodos mediastínicos aumentados de tamaño. Pequeña burbuja de aire en tronco venoso braquio cefálico. Parénquima pulmonar de adecuada densidad. No se observan condensaciones ni derrame pleural.
Impresión: Examen negativo para tromboembolismo pulmonar.